TC de tórax

Hallazgos:
Árbol traqueo-bronquial permeable. No se observa imagen de condensación. Nódulo solido subpleural de 3 mm en el segmento posterior del lóbulo superior derecho (Imagen 107). No han aparecido otros nódulos. Quiste aéreo en el segmento basal lateral del lóbulo inferior izquierdo. Superficie pleural y pericardio sin alteraciones. Catéter de quimioterapia yugular derecha con su extremo distal insinuado en aurícula derecha. Corazón de tamaño normal. Grandes vasos mediastínicos de calibre y trayecto normal. No se observa linfonodos cervicales, mediastínicos o hiliares mayores de 10 mm. Esqueleto óseo sin lesiones traumáticas ni infiltrativas. Pequeño nódulo hipodenso tiroideo derecho de 4 mm.

Impresión:
Pequeño nódulo del lóbulo superior derecho sin cambios con respecto a examen previo.